Hallazgos:
Árbol tráqueo-bronquial principal permeable. Grandes vasos mediastínicos de trayecto y calibre normal. Pulmones bien insuflados. Opacidades mal delimitadas en el lóbulo medio, segmentos posteriores y superiores de ambos lóbulos inferiores y segmento posterior del lóbulo superior derecho. . No se observa derrame pleural ni neumotórax. No se observa linfonodos mediastínicos aumentados de tamaño. Corazón de tamaño normal. Rasgo de fractura a nivel del tercio medio de la clavícula izquierda y del quinto y sexto arcos costales derechos, sin desplazamiento significativos.

Impresión diagnóstica:
Múltiples opacidades según lo descrito. Dado el contexto del paciente pueden corresponder a focos de contusión pulmonares. Controlar. Fractura del tercio medio de la clavícula izquierda y del quinto y sexto arcos costales derechos. /addendum 7/13/2013 Addendum escrito por: Addendum: (23:36) AGREGAR: Rasgo de fractura oblicuo del tercio medio del esternón, mínimamente desplazado en 2 mm. Se le notifica al